TC de tórax

Descripción de hallazgos:
Adecuada opacificación de la arteria pulmonar y sus ramas. No se identifican defectos de llene sugerentes trombos en el árbol arterial pulmonar. Corazón de tamaño conservado. Ateromatosis calcificada de vasos coronarios. El tronco de la arteria pulmonar de calibre normal, mide 28mm. Grandes vasos mediastínicos de calibre conservado. Ateromatosis calcificada del arco aórtico y aorta descendente. No se reconoce derrame pleural ni pericárdico. No se identifica adenopatías. Árbol traqueo-bronquial principal permeable. Secreciones endotraqueales e imágenes de impactación mucosa bronquial. Pequeñas bronquiectasias y bronquioloectasias en los segmentos basal medial y basal anteromedial de los lóbulos inferiores. Opacidades nodulares mal definidas biapicales, algunas retractiles y parcialmente calcificadas, de aspecto secuelar. Opacidad nodular irregular y con centro radiolúcido apical derecha de 7 mm (imágen 58). Algunas opacidades nodulares peribronquiales mal definidas bilaterales, mayores en lóbulos inferiores. Tenues áreas parcheadas parcialmente definidas con atenuación en vidrio esmerilado, de predominio en ambos lóbulos superiores, inespecíficas. Atelectasias subsegmentarias bibasales. Aplastamiento y acuñamiento anterior de los cuerpos vertebrales de T5 y T9. Aplastamientos de los cuerpos vertebrales de L1 y L2. Fractura antigua del arco costal anterior de la sexta costilla izquierda.

Impresión diagnóstica:
Examen sin evidencia tromboembolismo pulmonar. Nódulo sólido apical derecho, indeterminado. Se sugiere controlar. Bronquiectasias y bronquioloectasias bibasales. Imágenes de impactación mucosa bronquial y pequeños nódulos perobronquiales bilaterales de aspecto inflamatorio. Ateromatosis aortocoronaria y de vasos coronarios. Fracturas por insuficiencia de los cuerpos vertebrales de T5, T9, L1 y L2.